DESCRIPCIÓN DE HALLAZGOS:
Masa mediastínica superior de aspecto neoplásico, heterogénea y con centro hipodenso, que mide 5.1 x 4.4 cm. en el eje axial, que desplaza las estructuras vasculares, el bronquio y esófago adyacente. Contacta íntimamente con la pared de la tráquea la cual se observa disminuida de calibre en el plano coronal. No se puede descartar invasión. Rodea en parte al tronco braquio cefálico derecho y la arteria subclavia y desplaza la vena cava superior, sin signos evidentes de invasión actual. En la región supraclavicular se observa una masa de similares características, que mide 4.2 x 2.5 cm. Circulación pulmonar conservada. Aorta torácica de trayecto y calibre conservado. Placas de ateroma calcificadas. Corazón de tamaño normal. Leve cantidad de líquido pericárdico. Linfonodos hiliares derechos aumentados de tamaño, el mayor de ellos de 14 mm. Enfisema pulmonar centrolobulillar bilateral mayor en los lóbulos superiores. Bronquiectasias cilíndricas en el segmento anterior del lóbulo superior derecho, lóbulo medio. Atelectasia de aspecto cicatricial en la língula. Nódulo de 6 mm. en el segmento superior del lóbulo inferior derecho. Nódulo de 2.0 x 1.5 cm. en el segmento basal lateral del lóbulo inferior derecho con impactación mucosa de la vía aérea distal adyacente. No se observa derrame pleural. Glándulas suprarrenales normales. No se observan lesiones óseas destructivas. Pequeños nódulos tiroideos como hallazgo incidental.

IMPRESIÓN:
Nódulos pulmonares derechos, de aspecto neoplásico. Masa mediastínica superior derecha y adenopatías hiliares derechas compatibles con metástasis ganglionares. Metástasis ganglionar supraclavicular derecha. Enfisema pulmonar. Bronquiectasias derechas.